TC de tórax

Descripción de hallazgos:
Árbol traqueo-bronquial principal permeable. Pulmones sin imágenes de condensación. Nódulo sólido basal izquierdo de 5 mm (imagen 268), sin cambios. Superficies pleurales y pericardio sin alteraciones. Corazón de tamaño normal. Grandes vasos mediastínicos de calibre y trayecto normales. Ateromatosis cálcica de la aorta descendente. No se observan linfonodos mayores de 10 mm. Leve espondilosis dorsal. Esqueleto torácico sin lesiones traumáticas ni infiltrativas. Bocio multinodular. Nódulo tiroideo izquierdo de 16 mm, sin cambios respecto a examen previo. Calcificaciones mamarias, sin cambios.

Impresión diagnóstica:
Nódulo pulmonar izquierdo estable. Ateromatosis cálcica aórtica.